TOMOGRAFÍA COMPUTADA DE TÓRAX
HALLAZGOS: Tráquea y árbol bronquial izquierdo permeables. Neumonectomía derecha. Pulmón izquierdo, sin imágenes de condensación ni nódulos sospechosos. Opacidad en vidrio esmerilado, periféricas en el lóbulo inferior de aspecto hipoventilatorio. Espacio post neumonectomía con minima cantidad de líquido. Imagen redondeada con calcificaciones parietales y contenido hipodenso de aproximadamente 37 mm de diámetro mayor, adyacente al esófago y al muñón bronquial derecho, sin cambios. Grandes vasos mediastínicos de calibre conservado. Corazón de tamaño normal. Linfonodos mediastínicos de tamaño normal. Cambios post toracoplastía derecha. Alambres de cerclaje esternales continuos.
IMPRESIÓN: Neumonectomía y toracoplastía derechas. Pequeña colección mediastínica derecha sin cambios.